Hallazgos: Árbol traqueo-bronquial principal permeable. No se identifican imágenes de condensación. Los nódulos pulmonares descritos en examen previo no han variado su tamaño. Superficies pleurales y pericardio sin alteraciones. Corazón de tamaño normal. Grandes vasos mediastínicos de trayecto y calibre normales. Placas ateromatosas a nivel del cayado aórtico, vasos supraaórticos y aorta descendente, algunas de ellas calcificadas. No se observan linfonodos mediastínicos mayores a 10 mm. Esqueleto torácico sin lesiones destructivas.
Impresión: Control de nódulos pulmonares sin variaciones en su tamaño respecto a examen previo. Ateromatosis aórtica y de vasos supraaórticos.